Tomografía computada de tórax
Hallazgos: Árbol tráqueo-bronquial principal permeable. Pulmones adecuadamente insuflados, sin imágenes de condensación ni nódulos sospechosos. Superficies pleurales y pericardio sin alteraciones. Corazon de tamaño normal. Aorta torácica y arteria pulmonar de calibre conservado. No se observan linfonodos mayores a 10 mm. Tiroides de aspecto normal. Esqueleto toracico sin lesiones.
Impresión: Examen sin evidencias de diseminación torácica de primario conocido.